TOMOGRAFÍA COMPUTADA DE TÓRAX
DESCRIPCIÓN DE HALLAZGOS: Tumor de hipófisis en estudio, cáncer de mama operado + quimio y radioterapia. No se cuenta con exámenes previos. Hallazgos. Vía aérea principal permeable. No se observa focos de condensación ni nódulos pulmonares. Finas imágenes lineales y en vidrio esmerilado subpleurales en lóbulo medio y, en menor medida, en el lóbulo superior derecho. No se observa derrame ni nódulos pleurales. Grandes vasos mediastínicos permeables y de calibre conservado. Calcificación parietal en el arco aórtico. Leve dilatación de arterias bronquiales derechas. Corazón de tamaño normal, no se observa derrame pericárdico. No se observan adenopatías. Signos de mastectomía derecha. Sin lesiones óseas de carácter agresivo.
IMPRESIÓN: Cambios actínicos pulmonares derechos. Leve dilatación de arterias bronquiales derechas.